Informe de TC de tórax

Hallazgos:
Aorta torácica de calibre y trayecto conservados en todos sus segmentos. La aorta ascendente mide 31 mm y el tronco de la arteria pulmonar 24 mm. No se observa flap de disección, hematoma mural ni úlceras penetrantes. Corazón de tamaño normal. Linfonodos mediastínicos de tamaño normal. Superficies pleurales y pericardio sin alteraciones. Árbol traqueo-bronquial principal permeable. Pulmones adecuadamente insuflados, con algunas imágenes en mosaico de predominio en lóbulos inferiores sugerentes de atrapamiento aéreo. No se observan imágenes de condensación.Escasos septos engrosados, especialmente en lóbulos superiores.

Impresión:
Examen sin evidencia de disección aórtica.Signos de atrapamiento aéreo.Discreto engrosamiento septal, inespecífico.